TC DE TÓRAX
HALLAZGOS: Árbol tráqueo principal permeable. Pulmones adecuadamente insuflados, sin imágenes de condensación. Numerosos nódulos pulmonares sólidos, bilaterales , menores de 5 mm. Superficies pleurales y pericardio sin alteraciones. Corazón de tamaño normal. Grandes mediastínicos de trayecto y calibre normal. No se observa linfonodos mediastínicos aumentados de tamaño. Esqueleto torácico sin lesiones. Destaca como variante anatómica fusión de segunda con tercera costilla izquierda.
IMPRESIÓN: Nódulos sólidos pulmonares bilaterales, compatibles con implantes secundarios.